Tomografía computada de tórax
Descripción de hallazgos: Examen técnicamente adecuado, con buena opacificación de la arteria pulmonar y sus ramas. Se identifican múltiples defectos de llene y dilatación en el árbol arterial pulmonar desde su bifurcación, con extensión a ramas lobares y sementarias, especialmente a derecha. No se identifican trombos intracavitarios. Tronco de la arteria pulmonar de 25 mm de diámetro. Cámaras cardiacas de tamaño conservado, con relación VD/VI < 1. Aorta de calibre normal, con placas de ateroma mixta, destacando una placa hipodensa en el aspecto inferior del arco aórtico, de superficie irregular. Ateromatosis de ramas supra aorticas y arterias coronarias. No se observan linfonodos mediastínicos aumentados de tamaño. Superficies pleurales sin alteraciones. No se identifica derrame pericárdico. Árbol traqueo-bronquial principal permeable. Campos pulmonares con opacidades en vidrio esmerilado bibasales que pueden ser por hipoventilación, sin imágenes de condensación ni nódulos. Mínimo enfisema paraseptal, mayor a derecha. Espondilosis dorsal. Pequeño nódulo hipodenso tiroideo izquierdo.
Impresión diagnóstica: Signos de tromboembolismo de aspecto agudo, sin signos de sobrecarga ventricular. Ateromatosis de aorta torácica, ramas supra aorticas y arterias coronarias, con placa de aspecto vulnerable en el arco aórtico. Pequeño nódulo tiroideo izquierdo. Minimo enfisema paraseptal.